Descripción de hallazgos:
Vía aérea principal permeable. Pequeña atelectasia de segmento basal posterior derecho. Opacidad poligonal de 6 mm. en segmento basal lateral derecho (img. 141). No se observan focos de condensación ni derrame pleural Superficies pleurales y pericárdica sin alteraciones. Corazón de tamaño normal. Grandes vasos mediastínicos de calibre y trayecto normal. El tronco de la arteria pulmonar mide 25 mm. y la aorta ascendente mide 27 mm. No se observan linfonodos mediastínicos de más de 10 mm. de diámetro. Esqueleto torácico sin lesiones destructivas.

Impresión:
Examen sin hallazgos sugerentes de diseminación en el tórax.